TC de tórax
Hallazgos: Tráquea y bronquios de calibre normal, permeables. Engrosamiento difuso de las paredes bronquiales. Múltiples nódulos pulmonares de distribución aleatoria de predominio en tercio medio y bases pulmonares, de márgenes irregulares, de distintos tamaños, hasta 10 mm, sin variación de tamaño. No se han agregado áreas de condensación. Mínimo engrosamiento septal en las bases pulmonares, también sin cambios. No se ha agregado derrame pleural. Corazón de tamaño y configuración normales. Arteria pulmonar de calibre normal. Aorta de calibre y trayecto normales. Catéter de quimioterapia en aurícula derecha No se observa adenopatías. Áreas radiolúcidas de bordes bien definidos en cuerpos vertebrales dorsolumbares, en sexto arco costal izquierdo esternón, de aspecto no agresivo, que no han variado. No se han agregado lesiones óseas destructivas. Aumento de tamaño de la glándula tiroides.
Impresión: Múltiples nódulos pulmonares bilaterales, estables. Bocio leve.